Hallazgos: Tráquea y bronquios permeables y de calibre normal. Tubo traqueal a 4,5 cm de la carina. Moderado derrame pleural bilateral, simétrico. Condensación en ambos lóbulos inferiores principalmente en segmentos posteriores asociado al derrame. Grandes vasos de configuración normal. La aorta ascendente mide 25 mm y la descendente 20 mm. El tronco de la arteria pulmonar mide 28 mm. Corazón de tamaño normal. Linfonodos hiliares y mediastínicos sin alteración.
Impresión diagnóstica: Moderado derrame pleural bilateral. Condensación en segmentos posteriores de ambos lóbulos inferiores asociado al derrame.